Antecedentes clínicos: Obs neo oculto.
Hallazgos: Tráquea y bronquios permeables. No se observan focos de condensación. Nódulo de 4 mm en el lóbulo inferior derecho (imagen 164). Otro nódulo 3 mm en el mismo lóbulo (imagen 178). Banda atelectásica subsegmentaria en el lóbulo superior derecho No se observa engrosamiento o derrame pleural. Aorta torácica y arteria pulmonar de calibre conservado. Corazón de tamaño normal. No se observan adenopatías hiliares o mediastínicas. Linfonodos cervicales inferiores y axilares normales. Pequeña hernia hiatal por deslizamiento. Estructura ósea sin lesiones destructivas o infiltrativas.
Impresión diagnóstica: Pequeños nódulos pulmonares derechos inespecíficos.